Tomografía computada de tórax
Descripción de hallazgos: Árbol tráqueo bronquial principal permeable. Arteria pulmonar de calibre 33 mm, restantes vasos mediastínicos sin alteraciones. En segmento anterior del lóbulo superior derecho se encuentran 2 nódulos bien delimitados, de 6 y 4 mm (imagen 48). En segmento basal anteromedial del lóbulo inferior izquierdo se encuentra un nódulo adyacente a superficie pleural de 3 mm (imagen 110). Leve enfisema centrolobulillar y paraseptal bilateral, en lóbulos superiores Densidades micronodulares centrolobulillares mal definidas difusas bilaterales, mayores en los lóbulos superiores, que predominan en la periferia y en la regiones anteriores de los lóbulos superiores, asociadas a vidrio esmerilado. Se identifica un patrón de atenuación en mosaico de los lóbulos inferiores, especialmente a derecha, que no se acentúa en adquisiciones en espiración. No se observa panalización. No se observa derrame pleural. Linfonodos hiliares bilaterales de hasta 14 mm. Linfonodos mediastínicos paratraqueales superiores e inferiores derechos, inferiores izquierdos y subcarinales de hasta 12 mm. Corazón de tamaño normal. No se observan lesiones óseas torácicas destructivas.
Impresión: Los hallazgos descritos a nivel del parénquima pulmonar pueden corresponder a una manifestación de enfermedad relacionada con tabaco. A pesar de no tener distribución perilinfática, por la presencia de micronódulos no es posible descartar neumoconiosis. Nódulos pulmonares derechos de naturaleza indeterminada. Enfisema pulmonar leve. Aumento de calibre del tronco de la arteria pulmonar, sugerente de hipertensión pulmonar. Adenopatías mediastínicas e hiliares bilaterales, inespecíficas.